Hallazgos:
Tubo traqueal bien posicionado. Tráquea y bronquios principales permeables. Parénquima pulmonar poco insuflado, presentando áreas de relleno alveolar de predominio periférico y en el campo pulmonar derecho. Derrame pleural bilateral de leve cuantía, asociado a atelectasia pasiva basal posterior bilateral. Con respecto al estudio previo ha disminuido la opacidad de relleno alveolar, y el derrame pleural, así como la atelectasia asociada. No observo neumotórax ni neumomediastino. Corazón y grandes vasos del mediastino de calibre y trayecto normal, vía venosa central bilateral, sonda enteral por esófago torácico con extremo distal dirigido hacia abdomen, no hay derrame pericárdico.

Impresión diagnóstica:
Focos de relleno alveolar de predominio periférico, de aspecto inflamatorio - Infeccioso, asociado a atelectasia pasiva basal y derrame pleural, con menor compromiso que en tomografía previa. No se demostró lesiones pulmonares cavitarias.